TOMOGRAFÍA COMPUTADA DE TÓRAX
HALLAZGOS: Árbol traqueo-bronquial principal permeable. No se observa imágenes de condensación. Algunas imágenes reticulares asociadas a escaso vidrio esmerilado periféricas en los lóbulos inferiores. Nódulos sólidos de 3 mm en segmento anterior de LSI (imagen 71 y 123) y superior de LII (imagen 131) Nódulo calcificado de 2 mm (imagen 173) en segmento basal lateral de LID, benigno. Superficies pleurales y pericardio sin alteraciones. Corazón de tamaño normal. Placas cálcicas en origen de vasos coronarios. Aneurisma del septo interauricular de 11 mm. Grandes vasos mediastínicos de trayecto y calibre normales. Ateromatosis aórtica. Linfoadenopatía paracardíaca derecha de 7 mm. No se observa otros linfonodos mediastínicos ni axilares aumentados de tamaño. Esqueleto torácico sin lesiones traumáticas ni infiltrativas evidentes. Pequeños nódulos hipodensos tiroideos.
IMPRESIÓN DIAGNÓSTICA: Pequeños nódulos pulmonares izquierdos, inespecíficos. Cambios fibróticos pulmonares bibasales incipientes. Ateromatosis aortocoronaria. Linfonodo paracardíaco derecho levemente aumentado de tamaño.